TC de tórax
Descripción de hallazgos: Vía aérea principal permeable. Imagen nodular en la carina, que puede corresponder a secreciones. No se observa focos de condensación ni nódulos. Tampoco derrame pleural. Trazas de enfisema centrolobulillar. Grandes vasos mediastínicos permeables y de calibre conservado. Placas de ateroma calcificadas y no calcificadas parietales aórticas y en el origen de los troncos supraaórticos. Corazón de tamaño normal, no se observa derrame pericárdico. Pequeñas calcificaciones en arterias coronarias. Nódulo hipodenso en el lóbulo tiroideo izquierdo de 31 mm y pequeño nódulo hipodenso en el lóbulo derecho. No se observaron adenopatías. Sin lesiones óseas de carácter infiltrativo.
Impresión: Sin evidencia de diseminación torácica. Ateromatosis aortocoronaria. Nódulos tiroideos.